Descripción de hallazgos:
Vía aérea principal permeable. No se observan imágenes de condensación. Dos nódulos sólidos de 7 y 5 mm en el segmento basal posterior del lóbulo inferior derecho sin cambios. Imagen quística aislada en el segmento basal posterior del lóbulo inferior derecho, sin cambios. Nódulo de 3 mm en segmento anterior del lóbulo superior izquierdo sin cambios. Superficies pleurales y pericárdicas sin alteraciones. No se observa derrame pleural. Corazón de tamaño normal. Grandes vasos mediastínicos de calibre y trayecto normales. El tronco de la arteria pulmonar mide 26 mm. y la aorta ascendente mide 35 mm. No se observan linfonodos mediastínicos mayores a 10 mm. No se observan lesiones destructivas en esqueleto torácico. Catéter venoso izquierdo con su extremo distal en vena braquiocefálica izquierda.

Impresión:
Nódulos pulmonares sin cambios respecto a examen previo.